Hallazgos:
Árbol tráqueo-bronquial principal permeable con algunas secreciones en su interior. Grandes vasos mediastínicos de trayecto y calibre normal. Pulmones bien insuflados. Enfisema centrolobulillar y paraseptal mayor en los lóbulos superiores Patrón reticular bilateral difuso de predominio basal asociado a nódulos calcificados entre 2 y 5 mm, de predominio en ambos lóbulos inferiores. No se observa panalización Leve derrame pleural bilateral. Linfonodos mediastínicos levemente aumentados de tamaño, algunos calcificados. Corazón aumentado de tamaño. Calcificaciones parietales en aorta, coronarias y válvulas aórtica y mitral. Musculos paraespinales atrofiados.

Impresión diagnóstica:
Enfisema pulmonar. Signos de enfermedad pulmonar intersticial sin características de UIP. Ateromatosis aortica y de arterias coronarias. Cardiomegalia.